Informe de TC de tórax

Hallazgos:
Tráquea y bronquios principales permeables, de calibre normal. Múltiples focos de vidrio esmerilado panlobares asociados áreas de condensación en lóbulos inferiores, de predominio periférico. Atelectasias subsegmentarias bibasales. Trazas de enfisema paraseptal y enfisema pulmonar paraseptal leve, de predomino apical y bilateral. Bronquiolectasias bibasales, mayores a derecha. No se observa panal. Sin nódulos, derrame pleural ni neumotórax. No se observa linfonodos mediastínicos mayores de 10 mm. Corazón de tamaño normal. Sin derrame pericárdico. Grandes vasos mediastínicos de trayecto y calibre normal. Ateromatosis calcificada en aorta y vasos supraaórticos. Esqueleto torácico sin lesiones infiltrativas ni traumáticas evidentes. Pequeña hernia hiatal por deslizamiento.

Impresión:
Hallazgos descritos son altamente sugerentes de neumonía por covid-19. Enfisema pulmonar. Bronquiolectasias bibasales. Ateromatosis de aorta y vasos supraaórticos. Hernia hiatal.